INFORME DE TC DE TÓRAX
DESCRIPCIÓN DE HALLAZGOS: Arbol traqueobronquial principal permeable. Grandes vasos mediastínicos de trayecto y calibre normal. Placas calcificadas en pared aórtica. Pulmones adecuadamente insuflados sin imágenes de condensación ni nódulos. No se observa derrame pleural ni neumotórax. No se observa linfonodos mediastínicos aumentados de tamaño. Corazón de tamaño normal. No se observa derrame pericárdico. Leve hernia diafragmática posterior derecha con contenido graso.
IMPRESIÓN: Examen sin signos de diseminación intratorácica.